HALLAZGOS:
Examen técnicamente adecuado, con buena opacificación de la arteria pulmonar y sus ramas. Defecto de llene ramas de arteria pulmonar para el segmento medial del lóbulo medio y basal posterior del lóbulo inferior izquierdo, compatible con trombosis. Tronco de la arteria pulmonar de 24 mm de diámetro. Cámaras cardiacas de tamaño aumentado, con relación VD/VI > 1. Grandes vasos mediastínicos sin alteraciones. Ateromatosis de la aorta descendente. Adenopatía paratraqueal izquierda de 10 mm. Superficies pleurales y pericardio sin alteraciones. Árbol traqueo-bronquial principal permeable. No se observa imágenes de condensación ni nódulos sospechosos. Atelectasias en banda en el lóbulo inferior derecho y língula.

IMPRESIÓN:
Tromboembolismo pulmonar, de aspecto reciente, segmentario para del lóbulo medio y lóbulo inferior izquierdo, con signos de sobrecarga ventricular. Atelectasias en banda del lóbulo inferior derecho y língula. hernia hiatal